Informe de TC de tórax

Hallazgos:
Vía aérea central permeable. Alteración pulmonar caracterizada por opacidades lineales, escaso retículo y bronquiectasias por tracción, sin panal, que se distribuye en forma asimétrica con mayor compromiso del campo pulmonar derecho, sin gradiente apical basal. Corazón levemente aumentado de tamaño. Arteria pulmonar de 30 mm, aorta ascendente 35 mm. Múltiples ganglios calcificados en hilio pulmonar derecho y el mediastino. En el plano pleural derecho se observa un par de engrosamientos nodulares hacia reborde medial del seno costofrénico, con retracción del parénquima adyacente, posiblemente residuales. No observo derrame pericárdico.

Impresión diagnóstica:
Enfermedad pulmonar intersticial, sin patrón característico de UIP. Adenopatías mediastínicas e hiliares calcificadas, probablemente en el contexto de enfermedad granulomatosa antigua. Ateromatosis aórtica.